Tomografía computada de tórax

Hallazgos:
Árbol traqueo-bronquial principal permeable. Enfisema centrolobulillar y paraseptal en lóbulos superiores, mayor a derecha. No se observan imágenes de condensación ni nódulos mayores de 4 mm. Superficies pleurales y pericardio sin alteraciones. Corazón levemente aumentado de tamaño. Ateromatosis coronaria. Catéter venoso central yugular derecho con extremo distal en aurícula derecha. Grandes vasos mediastínicos de trayecto normales. Placas de ateroma a nivel de arco aórtico y aorta descendente. En la aorta ascendente no se observan placas cálcicas. Leve dilatación del tronco de la arteria pulmonar de 30 mm. Linfonodo paratraqueal derecho de 11 mm. No se observan otros linfonodos mediastínicos aumentados de tamaño. Esqueleto torácico sin lesiones líticas evidentes. Fractura antigua a nivel del séptimo arco costal izquierdo. Leve espondilosis dorsal.

Impresión:
Ateromatosis coronaria y aórtica. Enfisema pulmonar. Dilatación leve de tronco de la arteria pulmonar. Resto del examen sin cambios significativos respecto a estudios anteriores.